TC de tórax
Descripción de hallazgos: Examen técnicamente adecuado, con buena opacificación de la arteria pulmonar y sus ramas. No se observan defectos de llene en el árbol arterial pulmonar compatibles con trombos. Tronco de la arteria pulmonar de 25 mm de diámetro. Cámaras cardiacas de tamaño conservado, con relación VD/VI < 1. Grandes vasos mediastínicos sin alteraciones. No se observan linfonodos mediastínicos aumentados de tamaño. Superficies pleurales y pericardio sin alteraciones. Árbol traqueo-bronquial principal permeable. Focos de condensación en los segmentos basales de ambos lóbulos inferiores y focos de vidrio esmerilado en la periferia en el segmento posterior del lóbulo superior derecho, en el segmento lateral del lóbulo medio y en el segmento lingular. Segmentos visibles del abdomen sin alteraciones.
Impresión diagnóstica: Estudio sin evidencia de tromboembolismo pulmonar. Los hallazgos descritos son concordantes con neumonía multifocal COVID 19, con signos de organización en ambas bases pulmonares.